HALLAZGOS:
Arteria pulmonar y sus ramas lobares permeables. Existe una rama segmentaria para el segmento basal lateral del lóbulo inferior izquierdo con un defecto de llene distal del medio de contraste, asociado a una condensación del parenquima pulmonar de base pleural sugerentes de trombos e infarto pulmonar secundario. No existen signos de sobrecarga de sobrecarga ventricular. Aorta de trayecto y calibre normales Cavidades cardíacas de características habituales. No observo linfonodos mediastinicos aumentados de tamaño. Tráquea y bronquios principales permeables. Nódulo pulmonar en segmento ápicoposterior del lóbulo superior izquierdo de contornos especulados que mide 15 mm de diámetro máximo. Se identifican otro nódulo en el segmento medial del lóbulo superior derecho, también de contornos especulados, que mide 20 mm de diámetro y un tercer nódulo de 16 mm en el segmento basal posterior del lóbulo inferior derecho de similares características. En cortes abdominales bajos se identifica imagen de aspecto quístico renal izquierda.

IMPRESIÓN:
Signos de TEP agudo en rama subsegmentaria de arteria pulmonar izquierda, sin signos de sobre carga ventricular. Nódulos pulmonares bilaterales. Lesion probablemente quística renal izquierda